TC de tórax

Descripción de hallazgos:
Árbol traqueo bronquial principal permeable. Atelectasias lineales en los segmentos basales de ambos lóbulos inferiores. No se observan imágenes de condensación ni nódulos. Superficies pleurales y pericardio sin alteraciones Corazón de tamaño normal. Grandes vasos mediastínicos de trayecto y calibre normales No se observan linfonodos mediastínicos aumentados de tamaño. Esqueleto torácico sin lesiones.

Impresión diagnóstica:
Atelectasias basales bilaterales.